TOMOGRAFÍA COMPUTADA DE TÓRAX

HALLAZGOS:
Árbol traqueo-bronquial principal permeable. No se identifican imágenes de condensación ni nódulos sospechosos. Disminución del volumen pulmonar bilateral, con ascenso del hemidiafragma derecho. Atelectasias basales subsegmentarias bilaterales. Derrame pleural bilateral, de leve mayor cuantía que en estudio previo. Leve derrame pericárdico, asociado a engrosamiento y realce del pericardio. Corazón de tamaño aumentado. Grandes vasos mediastínicos de trayecto y calibre normales. No se observan linfonodos mediastínicos aumentados de tamaño. Adenopatías axilares de hasta 16 mm de diámetro mayor. Esqueleto torácico sin lesiones traumáticas ni infiltrativas evidentes.

IMPRESIÓN:
Atelectasias basales bilaterales, lo que puede estar en contexto de una miopatía lúpica. Leve derrame pleural bilateral y pericárdico, como signos de serositis. Cardiomegalia. Adenopatías axilares sin cambios significativos.